Informe de TC de tórax

Descripción de hallazgos:
Al comparar con examen anterior no se observan cambios en las opacidades pulmonares difusas visibles. No han aparecido otras alteraciones en el parénquima pulmonar. Superficies pleurales normales. Grandes vasos de configuración y calibre conservado. Corazón de tamaño normal. Pericardio sin alteración. Linfonodos hiliares y mediastínicos normales.

Impresión diagnóstica:
Neoplasia pulmonar en tratamiento, sin cambios significativos al comparar con estudio previo.